TC de tórax

Descripción de hallazgos:
Adecuada opacificación de la arteria pulmonar y sus ramas. No se aprecian defectos de llenado que sugieran trombos. Tronco de la arteria pulmonar mide 20 mm. Signos de trombosis de aspecto reciente en las venas axilar y subclavia izquierdas, extendiéndose al tronco venoso braquiocefálico e insinuándose en la vena cava superior. Elemento de densidad metálica en el trayecto de la vena subclavia izquierda. Restantes vasos mediastínicos de calibre normal. Cámaras cardiacas de tamaño normal, sin desviación de septo y con relación VD/VI menor a 1. Marcapasos en hemitórax izquierdo, con electrodo epicárdico con extremo en la pared anterior del VD. Enfisema de partes blandas de la pared torácica izquierda , postquirúrgico. Árbol tráqueo-bronquial principal permeable. Engrosamiento bronquial difuso. Atelectasias bibasales, en el aspecto declive del LSI y lóbulo medio. No se aprecian focos de condensación ni nódulos de aspecto sospechoso. Moderado derrame pleural bilateral, a derecha con signos de loculación. Adenopatías paratraqueales inferiores de hasta 10 mm. Nódulo tiroideo izquierdo hipodenso de 4 mm.

Impresión diagnóstica:
Examen negativo para tromboembolismo pulmonar. Trombosis de aspecto reciente de las venas axilar y subclavia izquierdas, y del tronco venoso braquiocefálico, con elementos de densidad metálica en trayecto de la vena subclavia. Derrame pleural moderado bilateral, con signos de loculación a derecha. Nódulo tiroideo izquierdo.